Informe de TC de tórax

Descripción de hallazgos:
Artefacto movimiento que degrada la calidad de la imagen. Árbol traqueo-bronquial principal permeable. Con leve engrosamiento bronquial difuso. Condensación de los segmentos basales del lóbulo inferior izquierdo y parcial del segmento apical del mismo lóbulo. Nódulo pulmonar sólido calcificado de 8 mm en el segmento apicoposterior del lóbulo superior izquierdo, no se identifican otros nódulos pulmonares mayores 5 mm de diámetro. Moderado derrame pleural izquierdo. Pericardio fino. Corazón aumentado de tamaño. Grandes vasos mediastínicos de trayecto normal. Tronco de la arteria pulmonar de 30 mm de diámetro que puede representar hipertensión pulmonar. Ateromatosis aórtico-coronaria calcificada. No se observan linfonodos mediastínicos aumentados de tamaño. Esqueleto torácico un cambio degenerativos, no se identifican lesiones destructivas ni traumáticas evidentes.

Impresión:
Neumonía del lóbulo inferior izquierdo. Hallazgos imagenológicos no patognomonicos de neumonía por Covid 19. Moderado derrame pleural izquierdo. Ateromatosis cálcica aortocoronaria. Cardiomegalia. Dilatación de la arteria pulmonar que puede representar hipertensión pulmonar.